HALLAZGOS:
Corazón aumentado de tamaño a expensas de las aurículas. Aorta torácica de trayecto y calibre conservado. Placas de ateromas en la pared aórtica distribuidas principalmente en el cayado y aorta descendente. También se observan placas cálcicas en arterias coronarias, parcialmente DA. Pulmones adecuadamente insuflados, sin focos de condensación. No se identifica derrame pleural. Leve cantidad de líquido pericárdico. Linfonodos hiliares y mediastínicos de tamaño normal. Las medidas de la aorta son las siguientes: - Anillo valvular: 26 mm. - Región sinusal: 37 mm. - Unión sinotubular: 29 mm. - Aorta ascendente: 35 mm. - Cayado aórtico: 28 mm. - Aorta descendente: 26 mm. Troncos supra aórticos permeables. Endoprótesis aorto ilíaca con extremo proximal yuxtarrenal y distal en ilíaca común, parcialmente visible. Embolización con sistema Amplatzer plug en arteria ilíaca común izquierda. No se identifican signos de endoleak ni cambios inflamatorios peri aneurismáticos evidentes. Saco aneurismático trombosado, de 54 mm de diámetro transverso. El resto de las ramas abdominales visibles de calibre normal y permeables.

IMPRESIÓN:
Cardiomegalia. Arteriosclerosis aórtica y coronaria. Leve derrame pericárdico. Endoprótesis aortoiliaca parcialmente visible, sin signos de complicación evidente. Se sugiere complementar con AngioTC abdominal.